TOMOGRAFÍA COMPUTADA DE TÓRAX

HALLAZGOS:
Árbol traqueo-bronquial principal permeable. No se observan imágenes de condensación. Nódulo sólido de 5 mm en segmento basal lateral del lóbulo inferior izquierdo (imagen 117, serie 2). Nódulo sólido de 2 mm en segmento apicoposterior del lóbulo superior izquierdo (imagen 25, serie 2). Nódulo en vidrio esmerilado de 2 mm en segmento superior del lóbulo inferior izquierdo (imagen 80, serie 2). Nódulo sólido de 4 mm en segmento superior del lóbulo inferior derecho (imagen 81, serie 2). Leve engrosamiento pleural apical bilateral que impresiona residual. Pericardio sin alteraciones. Corazón de tamaño normal. Grandes vasos mediastínicos de calibre y trayecto normal. No se observan linfonodos mediastínicos aumentados de tamaño. Tiroides de aspecto normal. Esqueleto torácico sin lesiones traumáticas ni infiltrativas evidentes. Múltiples lesiones focales hepáticas hipodensas de hasta 6 cm.

IMPRESIÓN:
Pequeños nódulos pulmonares bilaterales de naturaleza indeterminada.